Informe de TC de tórax
Hallazgos: Pequeños nódulos pulmonares bilaterales. Uno de ellos mide 5 mm se ubica en el lóbulo superior derecho (imagen 36), otro de 4 mm en el lóbulo superior izquierdo (imagen 46) y nódulo de 3 mm en el segmento superior del lóbulo inferior izquierdo (imagen 60). Ascenso del diafragma. Atelectasias basales bilaterales. No se observa derrame pleural. Grandes vasos del mediastino de trayecto y calibre conservado. Ateroesclerosis aórtica y coronaria. Corazón de tamaño normal. No se observan adenopatías hiliares o mediastínicas. Tiroides aumentada de volumen con nódulos en su espesor, el de mayor tamaño de 3,4 cm ubicado en el lóbulo derecho. No se observan lesiones óseas destructivas.
Impresión: Pequeños nódulos pulmonares de naturaleza indeterminada. Ateroesclerosis aórtica y coronaria. Bocio multinodular.